Tomografía computada de tórax

Hallazgos:
Vía aérea central principal permeable. No se observan focos de condensación ni nódulos pulmonares sospechosos. Opacidad nodular poligonal en la periferia del lóbulo inferior izquierdo de 5 mm, con aspecto de linfonodo intrapulmonar. Grandes vasos mediastínicos de calibre y trayecto conservados. Vena hemiácigos drena hacia el sistema ácigos a través del cayado y también directamente al tronco braquiocefálico izquierdo como variante anatómica. Corazón de tamaño normal. Superficies pleurales y pericardio sin alteraciones. Esqueleto torácico sin lesiones agresivas.

Impresión diagnóstica:
Estudio torácico sin hallazgos patológicos significativos.